TC DE TÓRAX
HALLAZGOS: Nódulo de 6.4 mm. de diámetro en el segmento basal anterior del lóbulo inferior derecho sin cambios. Nódulo en el segmento basal antero-medial del lóbulo inferior izquierdo de 6.3 mm. (medía 5 mm.). Persisten imágenes de linfangitis carcinomatosa comprometiendo e principalmente los lobulos inferiores. Se han hecho evidente además en el lobulo superior izquierdo. Aumento de tamaño de ganglios en el hilio derecho. Uno mide 1.6 cm. de diámetro (medía 7 mm) , otro mide 13 mm. (medía 5 mm.). Aumento de tamaño de ganglio hiliar izquierdo mide 13 mm. (en control previo era prácticamente imperceptible). Adenopatía pre-cardíaca de 1.8 cm., en control previo medía 16 mm. En restp del mediastino no se observa cambios significativos. Cámaras cardíacas de tamaño normal. No se observa derrame pericárdico.